Tomografía computada de tórax

Hallazgos:
Vía aérea permeable, traqueostomía sin cambios. Se han agregado focos de condensación peribroncovasculares en todos los lóbulos y ha aumentado el derrame pleural bilateral, siendo de cuantía leve. Leve derrame pericárdico. Corazón y vasos del mediastino sin cambios. Catéter central periférico derecho con extremo distal en vena cava superior. Linfonodos mediastínicos de hasta 10 mm. Resto del examen sin nuevos hallazgos que consignar.